Descripción de hallazgos:
Bronquiectasis e impactación mucosa del lóbulo medio y língula, sin cambios. Pequeñas opacidades nodulares de 5 mm o menos, sin cambios al comparar con estudios previos. No se observa derrame pleural. Grandes vasos de trayecto y calibre conservado. Corazón de tamaño normal. Linfonodos hiliares y mediastínicos sin alteraciones.

Impresión:
Examen sin cambios significativos al comparar con estudios previos.